Tomografía computada de tórax

ANTECEDENTES CLINICOS: Estudio previo a recambio de válvula aórtico-mitral. Deformidad torácica, con aumento de su diámetro antero-posterior. Árbol traqueo-bronquial principal permeable. Pulmones adecuadamente insuflados, sin imágenes de condensaci{on. Dos nódulos sólidos de 4 y 3 mm en el lóbulo inferior izquierdo (imágenes 84 y 79). Dos nódulos de 2 y 4 mm en el lóbulo inferior izquierdo (imagen 93 y 95). Nódulo sólido de 2 mm en el segmento basal posterior del lóbulo inferior izquierdo (imagen 84). Atelectasias subsegmentarias bibasales. Derrame pleural laminar derecho. Superficie pericárdica sin alteraciones. Acentuada cardiomegalia. Grandes vasos mediastínicos de trayecto y calibre normales. Tronco de la arteria pulmonar de 28 mm de diámetro. Ateromatosis cálcica de la aorta y troncos supraaórticos No se observan linfonodos mediastínicos aumentados de tamaño. Acentuada disminución del tamaño renal bilateral, con al menos 3 lesiones quísticas a izquierda. Neumoperitoneo.

Impresión diagnóstica:
Nódulos pulmonares de aspecto indeterminado. Cardiomegalia. Ateromatosis cálcica de la aorta y troncos supraórticos. Signos de nefropatía crónica bilateral. Neumoperitoneo.